DESCRIPCIÓN DE HALLAZGOS:
Árbol tráqueo-bronquial principal permeable. Grandes vasos mediastínicos de trayecto y calibre normal. Neumotórax derecho moderado, asociado a atelectasia del lóbulo medio, parcial del segmento anterior del LSD y basal medial del LID. Pequeño foco de vidrio esmerilado en el segmento apical derecho. Escaso enfisema centrolubilillar bilateral. Tubo de drenaje pleural ingresando por pared costal derecha con su extremo distal en tercio medio y posterior. No se observa derrame pleural. Enfisema de partes blandas, adyacente a tubo pleural. No se observa linfonodos mediastínicos aumentados de tamaño. Corazón de tamaño normal.

IMPRESIÓN:
Moderado neumotórax derecho. Atelectasia del lóbulo medio y parcial del segmento anterior del LSD y basal medial del inferior derecho. Enfisema pulmonar.